Informe de TC de tórax
Hallazgos: Árbol traqueo-bronquial principal permeable. Impactación mucosa en el lóbulo medio. No se observa imágenes de condensación ni nódulos sospechosos. Superficies pleurales y pericardio sin alteraciones. Corazón de tamaño normal. Grandes vasos mediastínicos de trayecto y calibre normales, permeables. No se observa linfonodos mediastínicos aumentados de tamaño. Reservorio de quimioterapia ubicado en el tejido subcutáneo de la pared torácica superior derecha, con catéter con extremo distal en aurícula derecha. Esqueleto torácico sin lesiones traumáticas ni infiltrativas evidentes. Nódulos con densidad tejido adiposo y fina cápsula en el tejido adiposo subcutáneo de la pared torácica, el mayor en el hipocondrio derecho de 46 mm.
Impresión: Examen sin evidencia de diseminación de primario conocido. Nódulos de estirpe lipomatosa en pared torácica compatibles con lipomas.